Descripción de hallazgos:
Como hallazgo principal del examen se encontró una masa con densidad de partes blandas, de forma ovalada, bien delimitada ubicada en el mediastino anterior por delante del tronco de la arteria pulmonar, la masa mide 3,2 cm de diámetro mayor, presenta una densidad espontánea de 40 UH realzando hasta 55 UH tras la inyección de contraste endovenoso. No se observa otras alteraciones mediastínicas. Los pulmones se encuentran bien insuflados, sin presentar alteraciones densitométricas significativas. No observo derrame pleural. No observo lesiones óseas. Corazón de tamaño normal, no observo alteraciones pericárdicas. Aorta y arteria pulmonar de calibre y trayecto normal.

Impresión diagnóstica:
Los hallazgos descritos son compatibles con un timoma.